Hallazgos: Examen técnicamente adecuado, con adecuada opacificación arterial pulmonar y de sus ramas. No se observa defectos de llene en el árbol arterial pulmonar que sugieran la presencia de trombos. Tronco de arteria pulmonar de 26 mm de diámetro. Cámaras cardíacas de tamaño conservado, con relación VD/VI menor a 1. Aorta torácica permeable de calibre normal, sin hematomas parietales ni flap de disección. Troncos supraaórticos, tronco celíaco, arteria mesentérica superior y arterias renales permeables en el origen. Árbol traqueo-bronquial principal permeable. Foco de condensación del segmento lateral del lóbulo medio asociado a leve disminución de volumen. No se observan nódulos sospechosos. Pequeños nódulos sólidos de hasta 4 mm en ambos lóbulos inferiores (imágenes 149 173 185 186 194 y 214, serie 1). Tenue engrosamiento septal liso en segmento superior del LSD. Finas bandas atelectásicas subsegmentarias basales derechas. No se observa derrame pleural ni pericárdico. Adenopatías subcarinal de 14 mm, paratraqueal e hiliar derecha de 10 mm, mediastínica anterior precava de 9 mm y otra supraclavicular derecha de 11 mm. No se observa lesiones óseas traumáticas ni destructivas en el esqueleto torácico. Leve espondilosis dorsal. Disminución de la densidad hepática forma difusa.
Impresión: Neumonía del lóbulo medio, asociada a adenopatías mediastínicas, hiliar y supraclavicular derechas y a engrosamiento septal del LSD. Se sugiere controlar. Esteatosis hepática difusa.